TC de tórax
Descripción de hallazgos: Corazón y vasos del mediastino de calibre normal. Aorta alongada y tortuosa. No observo adenopatías mediastínicas, hiliares ni supraclaviculares. Tráquea y bronquios principales permeables. Alteración pulmonar difusa caracterizada por quistes subpleurales, opacidad reticular fina intralobulillar. Bronquiectasias por tracción y escasas zonas de panalización, comprometiendo tantos lóbulos superiores e inferiores y se asocia a incremento de la densidad del parénquima en vidrio esmerilado. Esófago torácico difusamente dilatados. No observo focos de consolidación parenquimatosa, tampoco derrame pleural.
Impresión diagnóstica: Enfermedad pulmonar difusa fibrosa de patrón no consistente con UIP. No se demostró foco de consolidación parenquimatosa.